TC de tórax

Hallazgos:
Árbol tráqueo-bronquial principal permeable. Pulmones bien insuflados, sin imágenes de condensación. Opacidad ovalada, bien definida, en segmento lingular superior, de 29 mm de diámetro mayor, en relación a clips quirúrgico, de aspecto post-quirúrgico. Adyacente se observa un pequeño engrosamiento cisural una opacidad nodular de 6 mm que no estaba presente en estudio anterior. Permanece sin cambios área de atenuación en vidrio esmerilado en segmento posterior del LSD, de 8 mm. Persisten pequeños nódulos pulmonares bilaterales inferiores a 4 mm, sin cambios significativos. No se observa áreas de engrosamiento pleural ni derrame pleural. No se observa linfonodos mediastínicos aumentados de tamaño. Grandes vasos mediastínicos de trayecto y calibre normal. Corazón de tamaño normal.

Impresión:
Cambios de aspecto post-quirúrgico en el segmento lingular superior, con pequeño engrosamiento cisural y opacidad nodular adyacente. Nódulos pulmonares bilaterales, de naturaleza indeterminada, sin cambios significativos.